HALLAZGOS: Árbol traqueo bronquial principal permeable. No se observan imágenes de condensación. Opacidades lineales de aspecto atelectásico bibasales y en língula. Persisten imágenes nodulares sólidas y en vidrio esmerilado en ambos campos pulmonares, la mayoría de menor tamaño y menor densidad. Las opacidades subpleurales basales derechas prácticamente han desaparecido. No se observa derrame pleural ni neumotórax. Grandes vasos mediastínicos de tamaño normal. Corazón de tamaño conservado. No se observa derrame pericárdico. Linfonodos paracardíacos bilaterales de menor tamaño, miden hasta 9 mm (previamente hasta 13 mm). Catéter subcutáneo con extremo distal intraperitoneal.
IMPRESIÓN: Nódulos y opacidades pulmonares bilaterales de menor tamaño y densidad que en estudio previo. Adenopatías paracardíacas bilaterales de menor tamaño.